Informe de TC de tórax

Hallazgos:
Árbol tráqueo-bronquial principal permeable. Grandes vasos mediastínicos de trayecto y calibre normal. Enfisema centrolobulillar bibasal de predominio izquierdo asociado bandas atelectásicas en segmentos basales posteriores. Se identifica en segmentos superiores pequeñas áreas de enfisema paraseptal. Condensación basal posterior izquierda, asociado a derrame pleural ipsilateral. No se observa linfonodos mediastínicos aumentados de tamaño. Corazón de tamaño normal. Pequeña hernia de Bochdalek basal derecha con contenido adiposo.

Impresión diagnóstica:
Enfisema centrolobulillar de predominio basal mayor a izquierda y paraseptal en lobulos superiores Condensación basal izquierda compatible con neumonia, asociado a leve derrame ipsilateral. Hernia de bochdalek derecha